Hallazgos:
Examen técnicamente adecuado, la opacificación del tronco arteria pulmonar y sus ramas principales. Se identifica defecto de llene central, que distal comprometer todo el lumen, que expande no el calibre del vaso de las rama arterial para segmento anterior de lóbulo superior derecho, que se extiende a proximal como un defecto lineal insinuándose en la arteria pulmonar derecha. Otro pequeño defecto de llene central que aumentada levemente calibre del vaso en las ramas para segmento medial del lóbulo medio. Como variante anatómica la arteria para el segmento lateral del lóbulo medio emerge en forma independiente. Defecto de llene destruye completamente el lumen de la rama del segmento inferior de la língula y otro subsegmentario anterior del lóbulo superior izquierdo. Han aparecido múltiples opacidades centrolobulillares nodulares de predominio en segmentos superiores de ambos lóbulos inferiores, no visualizadas en estudio previo, persistiendo las atelectasias de segmentos lateral y basal posterior ambos lóbulos inferiores, en el imagen sugerente de condensación en segmento basal posterior del lóbulo inferior izquierdo. Vía aérea principal permeable. Tubo traqueal a 50 mm de la carina. Engrosamiento difuso de las paredes bronquiales e impactaciones mucosas en los lóbulos inferiores. Grandes vasos mediastínicos de calibre y trayecto conservado. Ateromatosis calcificada aórtica y de vasos supraaórticos. Corazón de tamaño normal, con relación VD/VI < 1. Ateromatosis calcificada de vasos coronarios. Calcificaciones en los velos de la válvula aórtica. Leve enfisema centrolobulillar y paraseptal. Disminución del derrame pleural, persistiendo laminar izquierdo. No se identifica adenopatías hiliares ni mediastínicas. Sonda de alimentación cursando por esófago, avanzada a duodeno. Esqueleto sin lesiones infiltrativas. Catéter central derecho con extremo distal en vena braquiocefálica derecha.

Impresión:
Tromboembolismo pulmonar multisegmentario bilateral, con extensión parcial de parte de un trombo a la arteria pulmonar derecha, sin signos de sobrecarga ventricular derecha. Signos de bronquiolitis respiratoria de probable origen infeccioso en ambos lóbulos inferiores no visualizados en estudio previo, asociado a imagen sugerente de condensación basal posterior del LII. Disminución del derrame pleural bilateral, actualmente laminar a izquierda.